TC de tórax
Hallazgos: Tráquea y bronquios principales permeables. No se observa áreas de condensación ni signos de compromiso intersticial. No observo derrame pleural. Estructuras vasculares mediastínicas de calibre normal. Corazón de tamaño normal. No se observa derrame pericárdico. Hernia diafragmática póstero lateral derecha, con contenido adiposo. Linofonodos mediastínicos de tamaño normal Bazo de tamaño normal No se observa adenopatías cervicales ni axilares aumentadas de tamaño
Impresión diagnóstica: Control de Sarcoidosis, con desaparición de las imágenes pulmonares y adenopatías.